Informe de TC de tórax

Hallazgos:
Árbol traqueobronquial principal permeable. Áreas de retículo periférico asociado a vidrio esmerilado y bronquiectasias por tracción, mayor hacia las bases, además se observan pequeñas áreas de panalización en los aspectos anteriores de ambos lóbulos superiores, mayor izquierda. Los cambios parenquimatosos descritos no han variado con respecto estudio previo. Nódulo sólido 3 mm (imagen 185) en segmento superior del lóbulo inferior derecho. No se observan hallazgos sospechosos de malformación vascular. El nódulo del LID se comporta con un nódulo parenquimatoso de 13 mm (imagen 217), de similares características a lo observado en el estudio anterior, con captación de medio de contraste tardíamente. No han aparecido otros nódulos. Cambios quirúrgicos en el pulmón derecho. Grandes vasos mediastínicos de calibre normal. Ateromatosis aórtica, de vasos supraaórticos y coronaria. Corazón de tamaño normal. No observo linfonodos mediastínicos aumentados de tamaño. No identifico lesiones óseas de aspecto agresivo.

Impresión:
No se observan hallazgos sospechosos de malformación vascular. Nódulo parenquimatoso de 13 mm. en el LID, sin cambios de tamaño al comparar con estudio anterior. Enfermedad pulmonar intersticial sin variaciones significativas.